TC de tórax
Hallazgos: Árbol tráqueo-bronquial principal de calibre conservado. Atelectasias subsegmentarias bilaterales de los segmentos basales posteriores. Leves enfisema pulmonar. Pequeños nódulos, algunos con centro hipodenso de hasta 5 mm. Nódulo de 6 mm en el segmento anterior del LSD, No se observa derrame pleural. Linfonodos subcarinal, paratraqueal inferior e hiliar derecho de tamaño aumentado. Grandes vasos mediastínicos de trayecto y calibre normal. Calcificaciones parietales aórticas. Corazón de tamaño normal, sin derrame pericárdico. Nódulo del lóbulo tiroideo derecho de 20 mm. Linfonodos axilares aumentados de tamaño.
Impresión: No se observan signos de compromiso infeccioso pulmonar. Enfisema pulmonar. Pequeños nódulos bilaterales de naturaleza indeterminada. Atelectasias subsegmentarias bibasales. LInfonodos axilares aumentados de tamaño.